INFORME DE TC DE TÓRAX

HALLAZGOS:
Traquea y bronquios permeables. Derrame pleural derecho moderado a masivo que ocupa al menos el 50% del hemitórax, con densidad de líquido, homogéneo, sin evidente engrosamiento pleural en este examen. No se observan signos de tabicación. Leve derrame pleural izquierdo. Atelectasia parcial del segmento lateral del LM. Atelectasia de segmentos basales del LID asociado al derrame, en donde se observan algunas calcificaciones puntiformes que se distribuyen en forma semilunar, en torno a una estructura que pudiera corresponder a pulmón atelectásico. No se observa una masa pulmonar en este estudio. No se observan nódulos sospechosos. Cardiomegalia leve a expensas de crecimiento de cavidades izquierdas, asociado a leve derrame pericárdico. Aumento de calibre del tronco de la arteria pulmonar, que mide hasta 32mm. La porción ascendente de la aorta mide 31mm y su segmento descendente mide 23mm. Calcificaciones parietales aorto-coronarias. No se observan linfonodos mediastínicos aumentados de tamaño. Esqueleto torácico sin lesiones. Nódulo tiroideo izquierdo de 19mm.

IMPRESIÓN:
Moerado a severo derrame pleural derecho. Atelectasia de segmentos basales del lóbulo inferior asociado. Atelectasia parcial del segmento lateral del lóbulo medio. Cardiomegalia y aumento de calibre de la arteria pulmonar. Leve derrame pericárdico. Nódulo tiroídeo izquierdo.